Descripción de hallazgos: Tráquea y bronquios permeables, de calibre conservado. Parénquima pulmonar sin focos de condensación o nódulos sospechosos. Quiste de espacio aéreo en el LD de 5,6 x 5,3 cm, de contornos bien definidos y pared fina de 1 mm de grosor. Rechaza el parénquima adyacente y a la estructuras vasculares. En la región anterolateral presenta pequeños engrosamientos no mayores de 2 mm. No se observa evidente comunicación bronquial. Pequeño aumento atenuación en vidrio esmerilado adyacente, aislado. Superficies pleurales normales, sin derrame. Grandes vasos del mediastino de trayecto y calibre conservado. Corazón de tamaño normal. No se observan linfonodos hiliares o mediastínicos aumentados de tamaño. No se observan lesiones óseas.
Impresión: Quiste del espacio aéreo aislado en el LSD.